Descripción de hallazgos: Se obtiene adecuada opacificación del tronco de la arteria pulmonar y sus ramas. Defecto de llene compatible con trombo en arteria pulmonar derecha, con extensión de la rama superior e interlobar y compromiso de los segmentos apical y posterior del lóbulo superior, segmento medial del lóbulo medio, y segmentos basales y superior del lóbulo inferior. A izquierda compromiso de la arteria pulmonar izquierda con extensión hacia la língula superior y segmentos basales del lóbulo inferior. Tronco de la arteria pulmonar dilatado, mide 3,5 cms. Árbol tráqueo-bronquial principal permeable. Grandes vasos mediastínicos de trayecto y calibre normal. Pulmones bien insuflados, sin imágenes de condensación, con patrón en mosaico en lóbulos superiores y algunas bandas atelectasicas lineales, probablemente de origen de vascular. No se observa derrame pleural. No se observa linfonodos mediastínicos aumentados de tamaño. Corazón de tamaño normal, relación ventrículo derecho/ventrículo izquierdo mayor a uno. Liquido laminar pericardico que pudiera traducir cierto grado de derrame.
Impresión diagnóstica: Tromboembolismo pulmonar de ramas principales de arteria pulmonar, con extensión segmentaria, con signos de sobrecarga ventricular derecha e hipertensión pulmonar secundaria. Escaso derrame pericardico.